Tomografía computada de tórax

Descripción de hallazgos:
Tráquea y bronquios principales derecho e izquierdo permeables. Masa pulmonar espiculado en el segmento apical del lóbulo superior derecho de 5,5 x 4,5 x 5,8 cm en su diámetros axiales mayores y cefalocaudal respectivamente, con extensión hacia la región hiliar donde determina estenosis de los bronquios segmentarios para lóbulo superior derecho. Se asocia la presencia de numerosos nódulos pulmonares bilaterales de distribución al azar, algunos de bordes espiculados e irregulares y otros redondeados, así como también se observan otros cavitados. Los nódulos de mayor tamaño miden 1,9 y 1,7 cm en el lóbulo superior izquierdo y en el lóbulo medio respectivamente. Existe engrosamiento septal bilateral algo irregular, más prominente en el lóbulo superior derecho. Calcificación paracisural derecha. Corazón de tamaño normal. No se observa derrame pleural ni pericárdico. Aorta y tronco de la arteria pulmonar de calibre y trayecto conservados. Pequeñas placas calcificadas en origen de la arteria subclavia izquierda. Adenopatías paratraqueales superiores derechas y cervicales inferiores derechas de 11 mm e hiliares derechas de hasta 14 mm.. Calcificaciones en relación a linfonodos subcarinales e hiliares derechos. Esqueleto torácico sin lesiones infiltrativas evidentes. Cambios postquirúrgicos en relación al cuerpo vertebral de L2, con hundimiento de la plataforma superior. Nódulo suprarrenal derecho de 12 mm, con densidad menor a 10 UH.

Impresión:
Masa pulmonar en lóbulo superior derecho de aspecto neoplásico, asociada a numerosos nódulos pulmonares bilaterales con el aspecto de implantes secundarios. Signos de linfangitis carcinomatosa. Adenopatías mediastínicas paratraqueales, hiliares y cervicales inferiores derechas. Nódulo suprarrenal derecho, con las características de un adenoma.